Tomografía computada de tórax

Hallazgos:
Árbol traqueobronquial principal permeable. Enfisema paraseptal y centrolobulillar distribuido predominantemente en los lóbulos superiores. Densidad lineal de aspecto cicatricial en el lóbulo superior derecho, asociado a algunos nódulos calcificados. Nódulo calcificado de 5 mm de diámetro en el lobulo medio. Dos nodulos de 3 mm de diámetro en el segmento apical del lóbulo superior derecho, sin variaciones. El nódulo de 4 mm de diámetro del segmento anterior del lóbulo superior derecho ha desaparecido. Nódulo de 3 mm de diámetro en el segmento superior del lóbulo inferior izquierdo sin variaciones. No observo focos de condensación ni derrame pleural. Corazón de tamaño normal. No observo derrame pericárdico. Grandes vasos mediastínicos de configuración habitual. Los linfonodos mediastínicos visibles en tomografia previa, han disminuido de tamaño. Uno paratraqueal superior derecho de 7 mm disminuyó a 4 mm (medidos en el eje menor), uno paratraqueal inferior derecho de 8 mm disminuyó a 4 mm, uno aortopulmonar de 9,8 mm disminuyó a 6 mm, el subcarina de 15 mm disminuyó a 7 mm.

Impresión:
Nódulos bilaterales de aspecto indeterminado, sin cambios salvo el del segmento anterior del lobulo derecho que desapareció. Disminución de tamaño de linfonodos mediastinicos. Nódulos calcificados bilaterales de aspecto benigno Enfisema pulmonar.